Tomografía computada de tórax

Hallazgos:
Tráquea y bronquios principales permeables.. Lobectomía superior izquierda. No se observa alteraciones a nivel del muñón. Pulmón derecho adecuadamente insuflado. No se observan imágenes de condensación ni nódulos sospechosos. Superficies pleurales y pericardio sin alteraciones. Corazón de tamaño normal. Grandes vasos mediastínicos de trayecto y calibre normales. No se observan linfonodos mediastínicos aumentados de tamaño. Esqueleto torácico sin lesiones traumáticas ni infiltrativas evidentes.

Impresión:
Cambios post quirúrgicos de lobectomía superior izquierda.